Hallazgos:
Examen técnicamente adecuado, con buena opacificación de la arteria pulmonar y sus ramas. No se observan defectos de llene en el árbol arterial pulmonar compatibles con trombos. Tronco de la arteria pulmonar de 20 mm de diámetro. Cámaras cardiacas de tamaño conservado, con relación VD/VI < 1. Grandes vasos mediastínicos sin alteraciones. No se observan linfonodos mediastínicos aumentados de tamaño. Pericardio sin alteraciones. Árbol traqueo-bronquial principal permeable. Leve enfisema centrolobulillar. Pulmones parcialmente insuflados, sin imágenes de condensación. Bandas atelectásicas bibasales y opacidades parenquimatosas lineales en ápices pulmonares de aspecto cicatricial. Nódulos pulmonares calcificados en LSD de 10 y 5 mm (imagen 105 y 92 respectivamente). Nódulo pulmonar de 5 mm subpleural en el LSD, con el aspecto de linfonodo intrapulmonar. Esqueleto torácico sin lesiones traumáticas ni infiltrativas evidentes. Incidentalmente se observa una lesión hipodensa hepática de 27 mm, no caracterizable en este estudio.

Impresión diagnóstica:
Examen sin evidencias de tromboembolismo pulmonar. Leve enfisema centrolobulillar. Bandas atelectásicas bibasales. Nódulos pulmonares en LSD según lo descrito.